INFORME DE TC DE TÓRAX

HALLAZGOS:
Examen con limitaciones por artefactos de movimiento, adquisición en espiración. Árbol traqueo-bronquial principal permeable. Atelectasia parcial del lóbulo inferior izquierdo. Extensos focos parcheados de condensación y relleno alevolar de predominio peribroncovascular, bilaterales, áreas de vidrio esmerilado en lóbulo superior izquierdo. Derrame pleural bilateral leve , mayor a derecha. Cardiomegalia. Pericardio sin alteraciones. Ateromatosis calcificada aortica y coronaria. La arteria pulmonar mide 39 mm. Resto de grandes vasos de calibre y tamaño conservado No se observan linfonodos mediastínicos mayores a 10 mm. Esqueleto torácico sin lesiones traumáticas ni infiltrativas aparentes. Sonda enteral con extremo distal en estomago. En imagen de abdomen superior se observa atrofia renal bilateral.

IMPRESIÓN:
Extenso patrón de relleno alveolar multifocal, como primera posibilidad inflamatorio - infeccioso, parece menos probable compromiso pulmonar por su enfermedad de base. Derrame pleural leve bilateral. Cardiomegalia. Signos de hipertensión pulmonar.